Hallazgos: Tráquea y bronquios principales permeables. Ocupación parcial por material hipodenso consistente con secreciones del bronquio derecho. Pulmones poco insuflados, opacidad de relleno alveolar parcialmente nodular en ambos lóbulos superiores mayor a derecha. Focos retractiles de relleno alveolar en ambos lóbulos inferiores. Algunas opacidades en árbol en brote en lóbulo inferior derecho. Derrame pleural bilateral de leve cuantía. Derrame pericárdico laminar. Vía venosa yugular derecha con extremo en aurícula derecha. Sonda enteral por esófago torácico con extremo distal a nivel gástrico. Adenopatía de leve cardíaca izquierda de 10 mm.
Impresión diagnóstica: Opacidades pulmonares multifocales, sugerente de proceso inflamatorio - Infeccioso. Derrame pleural de leve cuantía bilateral. Derrame pericárdico laminar.